TC de tórax

Descripción de hallazgos:
Tráquea y bronquios fuentes permeables. Bronquiectasias cilíndricas en lóbulo superior derecho, lóbulo medio, língula y lóbulo inferior izquierdo, en su mayoría presentan contenido con aspecto de secreciones mucosas distales. Parénquima pulmonar sin focos de condensación. Se identifican opacidades nodulares centrolobulillares con distribución de árbol en brote, y algunas opacidades en vidrio esmerilado presentes en todos los lóbulos pulmonares. Nódulos pulmonares de hasta 4 mm en el LII (imágenes 201, 220 y 234), sin cambios significativos. Pericardio y superficies pleurales sin alteraciones. Corazón de tamaño normal.Cámaras cardiacas de tamaño conservado, con relación VD/VI < 1. Grandes vasos mediastínicos de calibre y trayecto normales. Discreta placa de ateroma calcificada en aorta abdominal. Arterias bronquiales bilaterales prominentes, se originan de la aorta descendente y miden hasta 2 mm de calibre. Linfonodos mediastínicos de tamaño normal. Adenopatía hiliar derecha de 10 mm. Esqueleto torácico sin alteraciones evidentes.

Impresión:
Arterias bronquiales bilaterales prominentes. Bronquiectasias bilaterales, con signos de bronquiolitis infecciosa bilateral e impactación mucosa distal. Adenopatía hiliar derecha. Pequeños nódulos pulmonares del LII sin cambios, de naturaleza indeterminada.